Hallazgos:
Árbol traqueo-bronquial principal permeable, con pequeño traqueocele posterolateral derecho de 5 mm. No se observa imágenes de condensación ni nódulos sospechosos. Tenues opacidades reticulares subpleurales en segmento lateral del lóbulo medio y segmento lingular inferior y, en menor medida, en los lóbulos inferiores, sin variación significativa. No se observa panal. Superficies pleurales y pericardio sin alteraciones. Corazón de tamaño normal. Ateromatosis coronaria. Calcificación de la válvula aórtica. Grandes vasos mediastínicos de calibre y trayecto normales. Ateromatosis aortica y de vasos supraaórticos. No se observan linfonodos mediastínicos mayores de 10 mm. Esqueleto torácico sin lesiones traumáticas ni infiltrativas evidentes. Pequeña hernia hiatal por deslizamiento. Calcificaciones mamarias puntiformes. Pequeño nódulo con densidad tejido adiposo en el espesor de músculos intercostales del sexto espacio lateral izquierdo, de 17 x 8 mm.

Impresión:
Leves cambios fibróticos pulmonares bilaterales. Ateromatosis aorto-coronaria. Pequeña hernia hiatal. Pequeño nódulo de estirpe lipomatosa intercostal izquierdo, posiblemente lipoma.